TC de tórax
Hallazgos: Tráquea y bronquios principales permeables, escasas secreciones adosadas a la pared traqueo bronquiales. Pulmones adecuadamente insuflados, tenues opacidades centrolobulillares en vidrio esmerilado bilaterales compatibles con bronquiolitis respiratoria. No observo enfisema significativo. Escasas imágenes de impactación mucosa bronquial. No se demostró nódulos pulmonares sospechosos. Cambios propios de cirugía de revascularización miocárdica, calcificaciones aórticas y coronarias. Corazón de tamaño normal. Pericardio fino y sin derrame.
Impresión: Bronquiolitis respiratoria, entidad vinculada al hábito tabáquico. Enfermedad ateromatosa aórtica y coronaria.